Informe de TC de tórax

Descripción de hallazgos:
Examen técnicamente limitado por artefactos de movimiento. Árbol traqueo-bronquial principal permeable. Pulmones hipoinsuflados. Derrame pleural leve bilateral, mayor a derecha Grandes vasos mediastínicos sin alteraciones. Linfonodos mediastínicos de tamaño normal. Corazón aumentado de tamaño. Cambios degenerativos a nivel de la columna torácica.

Impresión:
Derrame pleural bilateral, mayor a derecha. Cardiomegalia. Ateromatosis aortica.